Tomografía computada de tórax

Descripción de hallazgos:
Árbol traqueo-bronquial principal permeable. Los nódulos pulmonares cavitados y quistes no han variado. Leve disminución de tamaño del neumotórax del LSD. No se observa derrame pleural ni pericárdico. Corazón de tamaño normal. Grandes vasos mediastínicos de trayecto y calibre normales. No se observa linfonodos mediastínicos aumentados de tamaño. Esqueleto torácico sin lesiones traumáticas ni infiltrativas evidentes. Reservorio de quimioterapia pectoral izquierdo con extremo distal en vena cava superior.

Impresión:
Control de neumotórax del LSD, con leve disminución de tamaño respecto a estudio previo. Resto del estudio sin cambios significativos.